Tomografía computada de tórax

Hallazgos:
Árbol tráqueo-bronquial principal permeable. Abundantes placas ateromatosas en aorta toracica. Numerosos Nódulos pulmonares bilaterales, de distribución al azar y de diferentes tamaños. El mayor se ubica en el lobulo inferior derecho y mide aproximadamente 16 mm, Pequeños engrosamientos pleurales inespecíficos en hemitórax izquierdo. Numerosos linfonodos mediastínicos paratraqueales, menores de 10 mm en el eje menor. Corazón de tamaño normal. Cateter venoso con su extremo distal en vena cava superior. Nódulo tiroideo de 2,5 cm.

Impresión:
Nódulos pulmonares bilaterales compatibles con metástasis.